Hallazgos:
Traqueostomía. Secreciones en tráquea y bronquios principales, con ocupación completa del lumen del bronquio intermediario. Opacidades en vidrio esmerilado en el segmento anterior del lóbulo superior izquierdo. Condensación y atelectasia completa del lóbulo medio y lóbulo inferior derecho y parcial del lóbulo inferior izquierdo. Engrosamiento del intersticio axial y periférico del pulmón derecho. Nódulos pulmonares izquierdos de hasta 5 mm. Áreas de enfisema centrolobulillar izquierdo. Moderado derrame pleural derecho, con contornos convexos, asociado a burbujas de aire, algunas en posición no declive y realce de las hojas pleurales. Tubo de drenaje en espacio pleural derecho, a nivel posterolateral en su tercio medio. Corazón de tamaño conservado. Pericardio sin alteraciones. Aumento de calibre de la aorta ascendente, mide 41 mm. Placas de ateroma calcificadas en aorta torácica, ramas supraaórticas y arterias coronarias. Leve dilatación de arterias bronquiales hasta 4 mm. Linfonodos paratraqueales superiores e inferiores derechos aumentado de tamaño, miden hasta 11 mm. Linfonodos hiliares derechos de hasta 9 mm. Moderada dilatación de la vía biliar intra y extrahepática y conducto pancreático, el colédoco mide hasta 10 mm. Imagen hipodensa en el lumen de venas porta y mesentérica superior, que pudiera corresponder a trombo o a artefacto por flujo. Engrosamiento parietal difuso gástrico y de asas intestinales, de aspecto congestivo. Aumento de densidad del tejido adiposo del mesenterio y subcutáneo difuso, compatible con edema. Linfonodos en el eje celiaco de hasta 11 mm.

Impresión:
Condensación y atelectásica completa de lóbulo medio y lóbulo inferior derecho y parcial del lóbulo inferior izquierdo, con obstrucción del bronquio intermedio aparentemente por secreciones. Moderado derrame pleural derecho complicado, sugerente de empiema. Foco de vidrio esmerilado en lóbulo superior izquierdo, posiblemente de origen infeccioso-inflamatorio. Adenopatías mediastínicas, hiliares derechas y celiacas, inespecíficas. Leve dilatación de aorta ascendente. Ateroesclerosis aortocoronaria y de troncos supraaórticos. Moderada dilatación de la vía biliar intra y extrahepática. Signos de edema intersticial pulmonar derecho. Pequeños nódulos pulmonares izquierdos de naturaleza indeterminada.